Hallazgos: Árbol tráqueo bronquial principal permeable. No se observa focos de condensación ni nódulos de aspecto sospechoso. Pequeño nódulo pulmonar de 3 mm en el segmento basal lateral del lóbulo inferior izquierdo (imagen 236). Engrosamiento pleuropulmonar apical bilateral que puede ser de origen secuelar. Mínimo enfisema paraseptal en lóbulo superior derecho. No se observa derrame pleural. Pericardio sin alteraciones. Corazón de tamaño normal. Ateromatosis aórtica. Grandes vasos mediastínicos de trayecto y calibre conservados. No se observa linfonodos mediastínicos aumentados de tamaño. No se identifican lesiones óseas traumáticas ni infiltrativas. Pequeña hernia hiatal por deslizamiento. Calcificación puntiforme en el seno renal derecho.
Impresión: Mínimo enfisema pulmonar. Pequeña hernia hiatal por deslizamiento. Ateromatosis aórtica. Nefrolitiasis derecha no obstructiva.